Hallazgos: Árbol traqueo-bronquial principal permeable. No se observa foco de condensación ni nódulos sospechosos. Tenue retículo subpleural en el segmento lateral del lóbulo medio y posterior en ambos lóbulos inferiores, asociado a finas bandas atelectásicas, que persisten en adquisición en prono. No se observan bronquiectasias ni panal. No se observa derrame pleural ni pericárdico. Corazón de tamaño normal. Tronco de la arteria pulmonar mide 28 mm. Aorta de calibre normal. Ateromatosis aórtica. Catéter venoso central de inserción periférica izquierda con extremo distal en vena cava superior. Esófago de calibre normal. Esqueleto torácico sin lesiones destructivas. Fracturas costales antiguas consolidadas del 4to, 5to y 10° arcos costales derechos y 10º arco izquierdo. Disminución difusa de la densidad parenquimatosa hepática. Nódulo omental calcificado de 9 mm, de aspecto residual. IMPREISON: Tenue retículo subpleural en lóbulos inferiores y lóbulo medio, que pudiese corresponder a signos iniciales de enfermedad pulmonar difusa. Mínima ateromatosis aórtica. Esteatosis hepática.